TC de tórax
Hallazgos: Arbol tráqueo bronquial principal permeable. En el parénquima pulmonar llama la atención la presencia de pequeños focos de aumento de la densidad en vidrio esmerilado de distribución centro - lobulillar a nivel de la língula, asociado a engrosamiento de septos interlobulillares visibles en ambas bases pulmonares y los lóbulos inferiores, elementos que pueden corresponder a edema intersticial. No observo foco de condensación. Mínimo derrame pleural bilateral. Bandas densas de aspecto atelectásico bibasales posiblemente por Hipoinsuflación. No observo adenopatías mediastínicas. Aorta torácica de calibre normal con placas ateromatosas calcificadas parietales. Arteria pulmonar de calibre normal. Corazón de tamaño normal. No observo derrame ni calcificación pericárdica. Se observa adenopatías en ambas regiones axilares mayor a derecha.
Impresión: Signos sugerentes de edema pulmonar intersticial. Adenopatías axilares. No observo adenopatías mediastínicas.